INFORME DE TC DE TÓRAX
HALLAZGOS: Árbol traqueo bronquial principal permeable. Cardiomegalia global, con importante dilatación de aurícula derecha. No se identifica derrame pericárdico. Aorta y troncos supraaórticos principales de calibre normal. Ateromatosis cálcica de aorta ascendente, cayado y aorta descendente. Calcificaciones de arterias coronarias. Linfonodos mediastínicos dentro de rangos normales. Leve derrame pleural bibasal, con atelectasias de los segmentos dependientes, asociado a ocupación parcial de bronquios principales bibasales y tapones mucosos a nivel bronquial subsegmentario. No se observa neumotórax. Catéter subclavio derecho con extremo distal en aurícula derecha. Marcapaso unicameral ubicado en el tercio superior del hemitórax izquierdo, con electrodo en ventrículo derecho.
IMPRESIÓN: Leve derrame pleural bibasal. Atelectasias pasivas bibasales asociado a imágenes de impactación mucosa a nivel bronquial segmentario. Cardiomegalia global. Ateromatosis calcica de aorta y arterias coronarias. Marcapaso unicameral normosituado.